Descripción de hallazgos:
Arbol tráqueo bronquial principal permeable. Estructuras vasculares mediastínicas sin alteraciones. No se observa linfonodos mediastínicos aumentados de tamaño. Cámaras cardíacas de tamaño normal. Cuatro pequeños nódulos no mayores de 2 mm. de diámetro en el lobulo medio, nódulo de 2 mm. de diámetro en el segmento superior del lóbulo inferior derecho y dos nódulos periféricos de 4 mm. de diámetro en el segmento ápico posterior del lóbulo superior izquierdo, sin variaciones

Impresión:
Pequeños nódulos pulmonares de naturaleza indeterminada en los segmentos precisados, sin variaciones.